Informe de TC de tórax

Hallazgos:
Árbol traqueo bronquial principal permeable. Pulmones adecuadamente insuflados, sin imágenes de condensación. Persiste el pequeño nódulo de 4 mm en la periferia del segmento lateral del lóbulo medio, sin cambios con respecto a estudio anterior. Superficies pleurales y pericardio sin alteraciones. Corazón de tamaño normal. Grandes vasos mediastínicos de trayecto conservado. Persiste la leve dilatación de la raíz aórtica, sin cambios significativos. Pequeñas placas de ateroma calcificadas en la pared aórtica. No se observan linfonodos mediastínicos aumentados de tamaño. Esqueleto torácico sin lesiones.

Impresión:
Pequeño nódulo pulmonar en el lóbulo medio, sin cambios con respecto a estudio previo.